HALLAZGOS: Árbol traqueo bronquial de calibre normal y permeable. A nivel del arco póstero lateral de la séptima costilla derecha existe una lesión osteolítica, asociada a una pequeña área de condensación pulmonar con bronquioloectasias por tracción y bronquiectasias a este nivel, que son de similares características que en estudio previo en cuanto a extensión y tamaño. Existen además lesiones líticas asociadas a fracturas en el arco anterior de la 5ta y 6ta costillas derechas y arco posterior de la 8va y 9na costillas derechas, no visibles en estudio previo. No se identifican otras áreas de condensación ni masas pulmonares. No hay derrame pleural ni neumotórax. Aorta torácica, tronco de arteria pulmonar y troncos arteriales supra aórticos de calibres conservados y permeables. Pequeñas calcificaciones a nivel del arco aórtico. Corazón de tamaño normal sin derrame pericárdico. No se observan adenopatías mediastínicas.
IMPRESIÓN: En este control se observa que la lesión lítica de la séptima costilla derecha asociado a los cambios de aspecto fibrosos del parénquima pulmonar adyacente, se encuentran de similares características que en estudio previo. Lesiones osteoliticas de la 5ta, 6ta, 8va y 9na costillas derechas, asociadas a fracturas, de reciente aparición. Ateromatosis cálcica aórtica.